Informe de TC de tórax
Hallazgos: Árbol traqueo bronquial principal permeable. No se observan focos de condensación. Pequeña densidad lineal, mal definida, de 5 mm de diámetro en la língula inferior (I: 167), sin cambios significativos respecto a tomografía de Agosto del 2015. Enfisema centrolobulillar y paraseptal en los segmentos apicales de ambos lóbulos pulmonares superiores, más acentuado a derecha. Retículo intralobulillar fino de predominio posterior y periférico en ambos lóbulos inferiores, sin cambios significativos respecto a estudio previo. Superficie pleural y pericardio sin alteraciones. Corazón de tamaño normal. Ateromatosis cálcica de arterias coronarias. Grandes vasos mediastínicos de calibre y trayecto normales. Reservorio de quimioterapia en región pectoral derecha, con catéter venoso ingresando vena yugular derecha, con extremo distal en vena cava superior. No se observan linfonodos mediastínicos aumentados de tamaño. Esqueleto torácico sin lesiones óseas traumáticas ni destructivas. Espondilosis dorsal multisegmentaria. Persiste el aumento de calibre del esófago descrito en estudio previo, asociado a contenido líquido formando un nivel hidroaéreo en su tercio medio.
Impresión diagnóstica: Estudio sin evidencia de diseminación intra-torácica de primario conocido. El resto de los hallazgos descritos no presentan cambios significativos respecto a estudio previo.